TC de tórax
Descripción de hallazgos: Examen técnicamente limitado por artefacto de movimiento. Árbol traqueo-bronquial principal permeable, con engrosamiento de las paredes bronquiales. Pulmones hipoinsuflados, sin imágenes de condensación. Opacidades en vidrio esmerilado en el segmento posterior del LSD y segmento anterior del LSI, con bronquioloectasias por tracción, sin cambios. Leve enfisema centrolobulillar en la língula y paraseptal en ápice izquierdo. Estabilidad en tamaño de los nódulos sólidos en relación a la cisura mayor derecha (imagen 67) y en segmento basal lateral del LID (imagen 93). No han aparecido nuevos nódulos. No se observa derrame pleural ni pericárdico. Corazón y grandes vasos sin variaciones. Ateromatosis aórtica sin cambios. Linfonodo subcarinal de 10 mm, de leve mayor tamaño. Esqueleto torácico sin lesiones traumáticas ni infiltrativas evidentes.
Impresión diagnóstica: Nódulos pulmonares derechos, estables en tamaño. Leve enfisema pulmonar.